Informe de TC de tórax
Hallazgos: Examen técnicamente limitado por hipoinsuflacion pulmonar. Aumento de grosor de las paredes bronquiales. Ocupación de los lumenes bronquiales por secreciones en ambos lóbulos inferiores. Pequeños focos de condensación periféricos en segmentos basales de ambos lóbulos inferiores. Escaso enfisema paraseptal y centrolobulillar bilateral. Corazón de tamaño normal. Calcificaciones parietales aórticas y en territorio de arterias coronarias. Leve dilatación del tronco de la arteria pulmonar. Nódulos tiroideos bilaterales, a izquierda el de mayor tamaño, mide 10,3mm de diámetro. Acentuada escoliosis dorsolumbar.
Impresión diagnóstica: Enfisema y enfermedad de la via aérea, esta ultima caracterizada por aumento de grosor de las paredes bronquiales e impactación mucosa. Focos de condensacion bibasales compatibles con neumonia. Dilatación del tronco de la arteria pulmonar lo que puede traducir hipertensión pulmonar.